Informe de TC de tórax

Hallazgos:
Árbol traqueo-bronquial principal permeable. No se observa focos de condensación ni nódulos sospechosos. Superficies pleurales y pericardio sin alteraciones. Corazón de tamaño normal. Grandes vasos mediastínicos de trayecto y calibre normales. No se observa linfonodos mediastínicos aumentados de tamaño. Lesión lítica expansiva en el arco lateral de la 8° costilla derecha, con áreas de destrucción cortical, sin reacción perióstica, que mide aproximadamente 79 x 44 mm, se asocia a leve aumento de densidad de partes blandas adyacentes.

Impresión:
Lesión lítica de aspecto agresivo del octavo arco costal derecho. Considerar dentro de las posibilidades diagnosticas metástasis y plasmocitoma.